DESCRIPCIÓN DE HALLAZGOS:
Examen técnicamente limitado por artefacto de movimiento respiratorio. Árbol traqueo-bronquial principal permeable. Nódulo traqueal en la pared anterolateral derecha, sin cambios. Bronquio traqueal derecho como variante anatómica. Bronquiectasias y bronquiolectasias por tracción bilaterales, asociado a retículo intralobulillar y panal, de predominio en lóbulos superiores, de mayor extensión que en examen previo. Áreas de vidrio esmerilado con patrón en mosaico y focos de condensación parchados bilaterales. Superficies pleurales y pericardio sin alteraciones. Corazón de tamaño normal. Placas calcificadas aorticas y en arterias coronarias. Aorta de calibre normal. El tronco de la arteria pulmonar mide 33 mm, de calibre aumentado. Adenopatías mediastínicas de hasta 15 mm. Esqueleto torácico sin lesiones destructivas. Bocio multinodular.

IMPRESIÓN:
Enfermedad pulmonar fibrosante, patrón inconsistente con UIP, de mayor severidad que en examen previo. Focos de condensación multifocales y vidrio esmerilado, posiblemente en contexto infeccioso. Adenopatías mediastínicas, inespecíficas. Dilatación de la arteria pulmonar. Ateromatosis aortocoronaria. Bocio multinodular.